Descripción de hallazgos:
Vía aérea principal permeable, con escasas secreciones en bronquio fuente izquierdo. No se observa focos de condensación. Pequeño nódulo pulmonar subpleural de 3 mm en el segmento apical del lóbulo superior derecho (imagen 22, serie 3). No se observa nódulos pulmonares mayores de 4 mm. No se observa derrame pleural. Grandes vasos mediastínicos permeables y de calibre conservado. Placas de ateroma parcialmente calcificadas parietales aórticas. Corazón de tamaño normal. No se observa derrame pericárdico. Calcificaciones coronarias. Linfonodos mediastínicos de tamaño normal. Esqueleto torácico sin lesiones destructivas. Pequeña hernia hiatal por deslizamiento.

Impresión:
Pequeño nódulo pulmonar derecho de naturaleza indeterminada. Ateromatosis aortocoronaria.